Informe de TC de tórax

Hallazgos:
El tronco de la arteria pulmonar y sus ramas presentan adecuada opacificación tras la administración del medio de contraste. No se identifica defectos de llenado endoluminales. La relación ventrículo derecho - izquierdo es menor a 1. El tronco de la arteria pulmonar mide 33 mm de diámetro. No se identifica derrame pericárdico. Aorta de calibre conservado con algunas calcificaciones parietales. No se identifica linfonodos mediastínicos mayores de 10 mm de diámetro. Discreto engrosamiento peribroncovascular asociado a tenue vidrio esmerilado en forma difusa y bilateral, en el contexto de edema pulmonar. Derrame pleural bilateral de carácter leve.

Impresión:
Examen negativo para TEP. Los hallazgos descritos en el parénquima pulmonar podrían estar en el contexto de edema pulmonar. Correlacionar con antecedentes clínicos. Derrame pleural bilateral de carácter leve.